TOMOGRAFÍA COMPUTADA DE TÓRAX

DESCRIPCIÓN DE HALLAZGOS:
Árbol tráqueo-bronquial principal permeable. Masa pulmonar sólida de contorno lobulado en el segmento basal anterior y lateral de LID, que mide 57 x 47 x 35 mm en los ejes craneo caudal, transversal y anteroposterior respectivamente. . Nódulo pulmonar con base pleural de similares características que mide 21 x 14 mm inmediatamente inferior a la masa descrita. Opacidades en banda bibasales de aspecto atelectasico. Grandes vasos mediastínicos de trayecto y calibre normal. Pulmones bien insuflados, sin imágenes de condensación ni nódulos. No se observa derrame pleural. Linfonodos hiliares derechos de hasta 9 mm en su eje menor. Se observan algunos linfonodos interlobares e hiliares ipsilaterales menores de 1 cm en eje menor. Corazón de tamaño normal.

IMPRESIÓN:
Masa pulmonar de aspecto neoplásico en lobulo inferior derecho. Nodulo satelite de similares caracteristicas en el mismo lobulo. Adenopatías hiliares derechas.